Tomografía computada de tórax

Hallazgos:
Árbol traqueo-bronquial principal permeable. Sonda transesofágica avanzada al abdomen Cambios postquirúrgicos en esófago distal , no se demuestra colecciones, cambios inflamatorios del tejido adiposo que rodea anastomosis, ni otras evidencias de filtración, sondas de drenaje adyacentes al sitio de sutura. Bandas atelectásicas subsegmentarias bibasales y del segmento superior del LID, no se identifican imágenes de condensación. Nódulo sólido de 3 mm en el LM (imagen 90). Sin cambios. Leve derrame pleural bilateral. Corazón de tamaño normal, con calcificaciones coronarias. Aorta de calibre normal. Tronco de la arteria pulmonar de 32 mm. No se observa adenopatías mediastínicas ni hiliares. Linfonodos retrocrurales y para esofágicos de hasta 6 mm, inespecíficos. Esqueleto torácico sin lesiones traumáticas ni infiltrativas.

Impresión diagnóstica:
Cambios postquirúrgicos el tercio inferior del esófago. Bandas atelectásicas bilaterales. Leve derrame pleural bilateral. Leve dilatación de la arteria pulmonar.